Informe de TC de tórax
Hallazgos: Obstrucción de bronquio susegmentario apical derecho asociado a impactación mucosa y nódulos periféricos que siguen el trayecto de las estructuras bronquiales, que miden entre 3 y 10 mm. Resto del arbol traqueo-bronquial principal permeable. Pulmones sin imágenes de condensación Corazón de tamaño normal. Pericardio sin alteraciones. Grandes vasos mediastínicos de trayecto y calibre normales. El tronco de la arteria pulmonar mide 19 mm. Mínimas calcificaciones parietales en arco aórtico Linfonodo hiliar derecho levemente aumentado de tamaño. Esqueleto torácico sin lesiones. Incidentalmente se observa una imagen hiperdensa de 6 mm en segmento hepático VI.
Impresión: Obstrucción bronquial focal apical derecha con nódulos e impactación mucosa distal. Se sugiere controlar en 1 mes.